Tomografía computada de tórax

Hallazgos:
Tráquea y bronquios principales permeables. Escasas secreciones traqueales bajas. Cánula de traqueostomía bien posicionada. Disminución significativa de la densidad y extensión de las condensaciones multilobares, con reemplazo de algunas de ellas por vidrio esmerilado y retículo, asociados a dilataciones bronquiolares, de predominio periférico y de lóbulos inferiores. Resolución completa del derrame pleural derecho, derrame pleural laminar izquierdo. Cardiomegalia global, sin cambios. Pericardio fino. Grandes vasos mediastínicos permeables y de calibre conservado. Ateromatosis aórtica con placas mixtas, sin estenosis significativa. Menor tamaño de las adenopatías mediastínicas e hiliares. A modo de ejemplo, una adenopatía paratraqueal inferior derecha mide 12 mm (previo 16 mm). Catéter venoso epicutáneo izquierdo, con extremo distal localizado en vena innominada. Se ha retirado los catéteres yugular y epicutáneo derechos. Sonda enteral con extremo distal en fondo gástrico. Disminución del edema del tejido celular subcutáneo. Mejor delimitación de la colección localizada en el espesor del músculo esternotiroideo derecho, mide 14 x 11 mm, con disminución de los cambios edematosos cricundantes. Resto sin cambios.

Impresión:
Regresión significativa de los focos neumónicos bilaterales, con signos concordantes con la etapa fibroproliferativa del síndrome de distrés respiratorio. Persiste leve derrame pleural izquierdo de similar cuantía. Resolución del derrame pleural derecho. Menor tamaño de las adenopatías mediatínicas e hiliares. Mejor delimitación de la colección en el espesor del músculo esternotiroideo derecho y disminución de los cambios edematosos circundantes. Resto sin cambios significativos que consignar.